TC de tórax

Hallazgos:
Vía aérea principal permeable. Leve dilatación de algunos bronquios en lóbulos inferiores. Pulmones poco insuflados, sin imágenes de condensación. Leve enfisema centroacinar y paraseptal, de predominio en lóbulos superiores. Atelectasias subsegmentarias bibasales. Nódulos sólidos de morfología redondeada, dos de 10mm en segmento basal lateral del LID (imágenes 202 y 235), uno de 10 mm segmento posterior del LSI (imagen 127) y otro de 7mm en el segmento basal anteromedial del lóbulo inferior (imagen 246). Los restantes nódulos son menores de 3mm, por ejemplo en língula (imagen 157) y en segmento basal posterior del LII (imágenes 218 y 226). Discreto realce liso de la pleura parietal en el aspecto posterior del tercio medio de ambos campos pulmonares, sin engrosamientos nodulares evidentes. No se identifica derrame pleural ni pericárdico. Corazón de tamaño normal. Imagen con densidad adiposa en la pared septoapical del miocardio. Calcificaciones en vasos coronarios. Leve engrosamiento e hipodensidad homogénea del septo interauricular, lo que puede estar en contexto de lipomatosis. Tronco de la arteria pulmonar de 31 mm. Resto de los grandes vasos mediastínicos de trayecto y calibre normales. Placas ateromatosas mixtas aorticas. Adenopatía hiliar derecha de 10 mm. Pequeños linfonodos en tejido adiposo epipericardico menores a 4 mm. No se identifican lesiones óseas agresivas evidentes en el esqueleto torácico. Lesión con el aspecto de hemangioma en el cuerpo vertebral T3. Múltiples fracturas antiguas consolidadas en arcos costales anteriores derechos e izquierdos. Fracturas mal consolidadas con imagen de pseudoartrosis de los arcos posteriores de las 10ª y 11ª costillas izquierdas.

Impresión diagnóstica:
Nódulos pulmonares sólidos, los de mayor tamaño sospechosos de implantes secundarios dado antecedentes de neoplasia. Leve enfisema pulmonar. Ateromatosis aórtica y de vasos coronarios. Reemplazo adiposo en miocardio, que impresiona corresponder a secuela de infarto. Adenopatía hiliar derecha. Fracturas antiguas bilaterales, algunas con pseudoartrosis a izquierda.